INFORME DE TC DE TÓRAX
HALLAZGOS: No se observan defectos de llene endovasculares en el árbol arterial pulmonar compatibles con trombos. Tronco de la arteria pulmonar de 23 mm de diámetro. Relación VD/VI < 1. Ambos valores en rango normal. Grandes vasos mediastínicos de calibre y trayecto normales. Aorta con calcificaciones en su pared. No se observan linfonodos mediastínicos aumentados de tamaño. Corazón de tamaño normal. Superficies pleurales y pericardio sin alteraciones. Traquea intratoráxica con una pequeña opacidad nodular, probablemente secresiones. Bronquiectasia cilindrica del LID. Pulmones sin imágenes de condensación ni nódulos. Banda cicatrizal en el lóbulo superior derecho. Catéter yugular derecho con su extremo distal en la vena cava superior.
IMPRESIÓN DIAGNÓSTICA: Examen sin evidencias de tromboembolismo pulmonar. Ateromatosis aórtica.